TC de tórax
Descripción de hallazgos: Estudio obtenido en espiración, lo que limita la evaluación del parénquima pulmonar. Árbol traqueo-bronquial principal permeable. Opacidades en vidrio esmerilado en ambos campos pulmonares, que predominan en los lóbulos inferiores y aspecto decúbito, probablemente secundarias a hipoinsuflación. Algunas áreas de perfusión en mosaico bilaterales. Nódulo sólido de 5 mm en el segmento basal lateral del LII (imagen 123). Quiste de 16 mm en el segmento basal anterior del LID. No se observan imágenes de condensación. Superficies pleurales y pericardio sin alteraciones. Corazón aumentado de tamaño. Grandes vasos mediastínicos de trayecto y calibre normales. Placas de ateroma en aorta torácica. No se observan linfonodos mediastínicos aumentados de tamaño. Pequeña hernia hiatal por deslizamiento. Esqueleto torácico sin lesiones traumáticas ni infiltrativas evidentes.
Impresión: Areas de perfusión en mosaico bilaterales. Considerar enfermedad de vía aérea pequeña. Nódulo pulmonar izquierdo, indetermindado. Quiste pulmonar en LID. Cardiomegalia. Ateromatosis aórtica. Pequeña hernia hiatal por deslizamiento.